Informe de TC de tórax

Descripción de hallazgos:
Vía aérea principal permeable. Engrosamiento bronquial difuso. Secreciones traqueales. Parénquima pulmonar con atenuación en mosaico bilateral difusa, con disminución de calibre de vasos en las áreas hipodensas, especialmente en el pulmón izquierdo. Trazas de enfisema centrolobulillar. Nódulos calcificados en los segmentos ápico-posterior del LSI, lingulares y posterior del LSD, asociado a algunas bandas atelectásicas, de aspecto secuelar. No se observa imágenes de condensación ni nódulos sospechosos. Tenues opacidades en vidrio esmerilado parcheadas peribroncovasculares en el pulmón derecho. No se observa derrame pleural. Corazón de tamaño normal, sin signos de derrame. Dilatación de la aorta ascendente de hasta 51 mm. Resto de los vasos mediastínicos permeables, de trayecto y calibre normales. El tronco de la arteria pulmonar mide 26 mm. Adenopatías paratraqueales superior derecha 12 mm e inferior izquierda de 10 mm. Lesión esclerótica del aspecto posterolateral del 4° arco costal izquierdo, compatible con foco de enostosis. Lesión hipodensa de bordes escleróticos en el aspecto lateral del 7° arco costal izquierdo, de aspecto no agresivo. Hernia hiatal por deslizamiento, con fondo y parte del cuerpo gástrico ascendidos al tórax.

Impresión diagnóstica:
Opacidades en vidrio esmerilado del pulmón derecho, que puede ser de origen inflamatorio. Aneurisma de la aorta ascendente. Adenopatías mediastínicas. Hernia hiatal.